TC DE TÓRAX

HALLAZGOS:
Tráquea y bronquios principales permeables. Estructuras vasculares mediastínicas de trayecto y calibre normales. No se observa linfonodos mediastínicos aumentado de tamaño Densidades irregulares corticopleurales en ambos lóbulos superiores, sin cambios. El nódulo de 4 mm en el lóbulo inferior derecho (imagen 157) no presenta cambios. Corazón de tamaño normal. Pericardio fino. Cambios postquirúrgicos en la región mamaria izquierda.

IMPRESIÓN DIAGNÓSTICA:
Nódulo pulmonar derecho, estable tamaño. Densidades pleuropulmonares en lóbulos superiores sin cambios.